Hallazgos:
Árbol traqueo-bronquial principal permeable. Moderado derrame pleural derecho con densidad líquida, sin signos de loculación. Mínimo derrame pleural basal izquierdo. Pequeños nódulos bilaterales menores de 5 mm. No se observan imágenes de condensación. Atelectasia parcial de los segmentos basales del lóbulo inferior derecho y subsegmentarias del lóbulo medio, asociadas a áreas de atenuación en vidrio esmerilado adyacentes. Atelectasias subsegmentarias basales izquierdas. Pericardio sin alteraciones. Corazón de tamaño normal. Calcificaciones coronarias. Aumento de calibre del tronco de la arteria pulmonar hasta 34 mm. Aorta de calibre y trayecto normales. Ateromatosis cálcica aórtica y de vasos supra aórticos. No se observan linfonodos mediastínicos aumentados de tamaño. Nódulos tiroídeos bilaterales. Secuelas traumáticas costales anteriores derechas. Incidentalmente se observa disminución del grosor parenquimatoso renal izquierdo.

Impresión:
Moderado derrame pleural derecho. Mínimo derrame pleural basal izquierdo. Aumento de calibre del tronco de la arteria pulmonar. Ateromatosis aorto-coronaria y de vasos supra aórticos. Nódulos tiroídeos bilaterales.